Hallazgos: Árbol tráqueo-bronquial principal permeable. Disminución del diámetro antero-posterior de la traquea intratoracica. Bronquiectasias cilíndricas y varicosas en ambas bases, de predominio a izquierda. Grandes vasos mediastínicos de trayecto y calibre normal. Abundantes placas aorticas calcificadas. Pulmones hiperinsuflados, con importante enfisema paraseptal y centrolobulillar, Numerosos nódulos pulmonares bilaterales calcificados. Nódulo no calcificado de 3,5 mm en el segmento superior del lobulo inferior derecho. Dos nódulos no calcificado de 3 mm en el segmento apicoposterior del lobulo superior izquierdo. No se observa derrame pleural. Linfonodos mediastínicos aumentados de tamaño, de hasta 13 mm. Corazón de tamaño normal.
Impresión diagnóstica: Enfisema pulmonar . Nódulos pulmonares calcificados de aspecto benigno. Nódulos pulmonares no calcificados de naturaleza indeterminada. Ateromatosis calcica de la aorta.